Hallazgos:
Vía aérea principal permeable. Los quistes, las bronquiectasias, el vidrio esmerilado y las áreas de mosaico descritos en el examen previo no presentan variaciones significativas. Los nódulos calcificados bilaterales y los nódulos intraquísticos no calcificados no presentan cambios. Ha aparecido un nódulo sólido de 4 mm (148) en el segmento anterior del lóbulo superior izquierdo y a nivel líquido intraquístico en el segmento lateral del lóbulo medio. Superficie pleural y pericardio sin alteraciones. Cambios postquirúrgicos de esófago-entero anastomosis. Corazón y grandes vasos mediastínicos sin alteraciones. Ateromatosis aórtica. Linfonodos mediastínicos de tamaño conservado. Secuela de fractura de la novena costilla derecha. En el resto del esqueleto torácico no se evidencian lesiones de aspecto agresivo. Catéter de quimioterapia con reservorio en el hemitórax superior izquierdo con extremo distal en vena cava superior.

Impresión diagnóstica:
Enfermedad pulmonar difusa con nódulos y quistes, con aparición de un pequeño nódulo sólido en el LSI, inespecífico. Ateromatosis aórtica.